Informe de TC de tórax
Descripción de hallazgos: Tráquea y bronquios principales permeables. Retículo intralobulillar periférico, bilateral, en los lóbulos superiores, medio e inferiores, sin un claro gradiente ápico - basal, asociado a bronquiectasias y bronquiolectasias por tracción. No se observa panalización. Tampoco condensaciones ni nódulos pulmonares sospechosos. Pequeños nódulos calcificados periféricos pulmonares bilaterales, algunos ramificados. Superficies pleurales lisas. Ateromatosis cálcica del cayado aórtico y de la aorta descendente. No se observa placas calcificadas en la aorta ascendente tubular. Corazón de tamaño normal. Ateromatosis cálcica extensa de todas las arterias coronarias. El tronco de la arteria pulmonar mide 32 mm. No se observan adenopatías mediastínicas. Distancia mínima de 2,5 mm entre el pericardio y la tabla interna del esternón, medido a nivel del cuerpo distal. Cambios degenerativos vertebrales, con disminución de altura de cuerpos vertebrales dorsales inferiores.
Impresión: Enfermedad pulmonar difusa fibrosante, con patrón de probable neumonía intersticial usual. Ateromatosis aórtica y coronaria, según lo descrito. Dilatación de la arteria pulmonar.